Tomografía computada de tórax
Hallazgos: Examen limitado por artefacto de movimiento respiratorio, que disminuye la calidad de la imagen. Se observa con buena opacificación de la arteria pulmonar y sus ramas. Defecto de llene central de la arteria pulmonar segmentaria basal anterior derecha. Tronco de la arteria pulmonar de 24 mm de diámetro. Calcificaciones del anillo mitral asociadas a aumento de tamaño de la aurícula izquierda. Relación VD/VI < 1. Ateromatosis cálcica de la aorta. Árbol traqueo-bronquial principal permeable. Patrón en mosaico bilateral, predominante en ambos lóbulos superiores. Opacidad en vidrio esmerilado asociada a nódulos centrolobulillares en LID. Opacidades alveolares periféricas de base pleural, de densidad heterogénea, en ambas bases. Atelectasias subsegmentarias en lóbulo medio y língula. Superficies pleurales y pericardio sin alteraciones. No se observan linfonodos mediastínicos aumentados de tamaño. Aumento de tamaño del lóbulo tiroideo derecho. Esqueleto torácico sin lesiones traumáticas ni infiltrativas evidentes.
Impresión: Trombo embolismo pulmonar segmentario derecho de aspecto agudo sin signos de sobrecarga ventricular derecha. Opacidades bilaterales de base pleural sugerentes de infarto-hemorragia pulmonar. Signos de bronquiolitis del LID. Cardiomegalia con signos de crecimiento auricular izquierdo.